Tomografía computada de tórax
Hallazgos: Ausencia de esternon medio y distal del cuerpo esternal, en contexto de cirugía previa. Árbol tráqueo-bronquial principal permeable. Grandes vasos mediastínicos de trayecto y calibre normal. La aorta ascendente mide 33mm, la descendente mide 26mm y el tronco de la arteria pulmonar mide 21mm. Pulmones bien insuflados, sin imágenes de condensación ni nódulos. No se observa derrame pleural. No se observa linfonodos mediastínicos aumentados de tamaño. Corazón de tamaño normal. Calcificaciones parietales aórticas y en arterias coronarias.
Impresión: Reseccion esternal Antigua, sin evidencias de recidiva tumoral. Ateromatosis aórtica y coronaria.